Informe de TC de tórax
Hallazgos: Se obtiene adecuado contraste de la arteria pulmonar y de sus ramas, la cual presenta un diámetro de hasta 24 mm previo a su bifurcación. Se observa un área de defecto de llene periférico, de ángulo obtuso, en la cara superior de la arteria pulmonar izquierda asociada a ausencia de contraste de ramas apico posteriores, y menor densidad del parénquima pulmonar del lóbulo superior izquierdo, También se observa estenosis de la emergencia de algunas ramas segmentarias, con dilatación post estenótica de éstas, hallazgos sugerentes de TEP crónico Se observa aumento de grosor del intersticio axial con disminución de calibre de los bronquios de los lóbulos superiores e incompleta amputación del bronquio del segmento apicoposterior izquierdo. Corazón de tamaño normal. Aorta de trayecto y calibre habitual Se observan múltiples placas de ateroma cálcico a nivel del cayado aórtico, aorta descendente y placas de ateroma a nivel del tronco braquiocefálico derecho. Adenopatías mediastínicas de hasta 17 mm a nivel paraesofágico derecho. Artefacto de movimiento lo que disminuye la calidad de la imagen del parénquima pulmonar. Pequeño foco de condensación del aspecto posterior del lóbulo superior derecho y banda atelectásica del lóbulo inferior izquierdo. Glándula tiroides aumentada de tamaño presenta un grosor de 20 mm en el eje antero posterior y extensión intratorácico. En su espesor se observan múltiples imágenes hipodensas, la mayor de 18 mm, con algunas calcificaciones asociadas. Hernia hiatal.
Impresión: Los hallazgos descritos a nivel de la arteria pulmonar izquierda y la hipodensidad del lóbulo superior izquierdo son sugerentes de TEP crónico. Aumento del grosor del intersticio axial principal en forma bilateral, hallazgo de carácter inespecífico Extensa ateromatosis de la aorta intratorácica y abdominal y sus ramas principales. Adenopatías mediastínicas. Bocio con extensión intratorácica e imágenes hipodensas sugerentes de nódulos, que se sugiere estudiar dirigidamente con ecografía.